Tomografía computada de tórax
Antecedentes: Neoplasia de ovario en tratamiento con quimioterapia.
Hallazgos: Tráquea y bronquios permeables. Ascenso del hemidiafragma derecho y atelectasia pasiva adyacente. No se observan focos de condensación ni nódulos sospechosos. No se observa derrame pleural. Aorta torácica y arteria pulmonar de calibre conservado. Vía venosa en vena cava superior. Corazón de tamaño normal. No se observan adenopatías hiliares o mediastínicas. Estructura ósea sin lesiones destructivas o infiltrativas.
Impresión: Examen sin hallazgos sugerentes diseminación en el tórax.